Descripción de hallazgos: Tráquea y bronquios principales de permeables, de calibre y grosor normal. Pulmones adecuadamente insuflados, presenta imágenes parcheadas en vidrio esmerilado centrales y periféricas en el lóbulo superior derecho. No se observa focos de condensación. No se observa engrosamiento pleural ni derrame. Linfonodos mediastínicos menores de 10 mm. Grandes vasos mediastínicos de calibre y trayecto conservado. Corazón de tamaño conservado. No se identifica derrame pericárdico. Esqueleto torácico sin imágenes infiltrativas.
Impresión: Focos de vidrio esmerilado en el lóbulo superior derecho de aspecto inflamatorio.